Descripción de hallazgos:
Vía aérea principal permeable. No se identifican imágenes de condensación ni nódulos pulmonares mayores de 6 mm. Superficies pleurales y pericardio sin alteraciones. Corazón de tamaño normal, con escasas calcificaciones coronarias. Grandes vasos mediastínicos de trayecto y calibre normales, con pequeñas placas marginales aórticas calcificadas. No se observan linfonodos mediastínicos aumentados de tamaño. Esqueleto torácico sin lesiones traumáticas. Cambios degenerativos intervertebrales multisegmentarios de la columna torácica. Esteatosis hepática difusa. Vesícula normalmente distendida, con cálculos parcialmente calcificados en su interior de hasta 10 mm.

Impresión:
Tomografía computada de tórax sin hallazgos de significado patológico. Esteatosis hepática difusa. Colecistolitiasis.